Tomografía computada de tórax

Hallazgos:
Cáncer de recto operado (2015). No se cuenta con exámenes previos. Hallazgos. Vía aérea principal permeable. Secreciones traqueales. No se observa focos de condensación ni nódulos pulmonares. Retículo subpleural bilateral con leve predominio basal, sin panalización ni bronquiectasias por tracción. No se observa derrame pleural. Grandes vasos mediastínicos permeables y de calibre normal. Placas de ateroma parietales aórticas. Corazón de tamaño normal, calcificaciones en arterias coronarias. No se observa derrame pericárdico. No se observaron adenopatías. Hernia hiatal, con fondo gástrico ascendido el tórax. El esófago está dilatado, con contenido líquido que alcanza hasta nivel cervical. Clips quirúrgicos en el mediastino visceral inferior. No se observa lesiones óseas de carácter agresivo.

Impresión:
Sin evidencia de diseminación torácica. Enfermedad pulmonar difusa con patrón indeterminado para neumonía intersticial usual. Ateromatosis aortocoronaria. Hernia hiatal.